Tomografía computada de tórax
Hallazgos: Vía aérea principal permeable. Leve dilatación bronquial en los lóbulos inferiores. No se observa focos de condensación ni nódulos pulmonares mayores de 4 mm. Pequeños nódulos calcificados en el lóbulo inferior izquierdo, benignos, sin cambios. Enfisema pulmonar centrolobulillar leve. Atelectasias subsegmentarias bibasales. Grandes vasos del mediastino permeables y de calibre conservado. Placas de ateroma parcialmente calcificadas aórticas y en troncos supraaórticos. Corazón de tamaño normal. No se observa derrame pericárdico. Linfonodos mediastínicos de tamaño normal. Pequeña hernia hiatal por deslizamiento. Esqueleto torácico sin lesiones destructivas.
Impresión: Sin evidencias de diseminación secundaria. Enfisema pulmonar. Ateromatosis aórtica. Pequeña hernia hiatal por deslizamiento.